TC de tórax

Antecedentes clínicos:
Sospecha de tromboembolismo pulmonar. Sepsis severa de foco pulmonar. Se dispone examen previo del 23-6-19 para comparar.

Hallazgos:
Examen técnicamente adecuado, con buena opacificación de arteria pulmonar de sus ramas. No se observa defectos de llene en el árbol arterial pulmonar compatibles con trombos. El tronco de la arteria pulmonar mide 24 mm de diámetro. Cámaras cardíacas son de tamaño conservado, con relación VD/VI menor a uno. No se observa derrame pleural. Pericardio fino. Grandes vasos mediastínicos de trayecto y calibre normales. Ateromatosis calcificada coronaria. No se observan linfonodos mediastínicos aumentados de tamaño. Vía aérea principal permeable. Los nódulos pulmonares centrolobulillares distribuidos de forma difusa son de considerable menor cuantía que en estudio previo. Las condensaciones parcheadas de los segmentos basales de lóbulos inferiores, lóbulo medio y língula prácticamente han desaparecido, persisten sólo algunas atelectasias segmentarias basales. Cambios degenerativos multisegmentarios de la columna dorsal. No se observa lesiones óseas traumáticas ni destructivas en el esqueleto torácico.

Impresión:
Examen sin evidencia de tromboembolismo pulmonar. Las condensaciones bilaterales y los nódulos pulmonares centrolobulillares han disminuido considerablemente en comparación a previo. Ateromatosis coronaria.